TOMOGRAFÍA COMPUTADA DE TÓRAX

Antecedentes clínicos: Sepsis de foco no precisado. Antecedente de hospitalización reciente en UPC por sepsis de foco urinario. Descartar COVID. Se compara con estudio del 04-04-20. Antecedentes: Árbol traqueobronquial principal permeable. Atelectasia - condensación de ambos segmento basales posteriores de los lóbulos inferiores, no presentes previamente y opacidad en banda en el segmento anterior del lóbulo superior izquierdo y en la língula, de mayor tamaño, posiblemente atelectásica. Granuloma calcificado en el lóbulo superior derecho, sin cambios. Nódulo de 6 mm en el lóbulo superior derecho (imagen 217), otro de 4 mm en el segmento posterior del LSD (imagen 184), ambos sin cambios. Leve enfisema paraseptal en el lóbulo superior derecho, sin cambios. Aumento del derrame pericárdico, actualmente moderado a severo, asociado a engrosamiento e hiperrealce del pericardio. Corazón de tamaño normal. Moderada cuantía de derrame pleural bilateral, de densidad líquida, no presente previamente. Falta de representación de la vena subclavia derecha, asociado a desarrollo de circulación colateral, posiblemente en contexto de trombosis crónica. El tronco de la arteria pulmonar mide 23 mm de diámetro. Grandes vasos mediastínicos de trayecto y calibre normal. Ateromatosis aortocoronaria y de vasos supraaórticos. No se observan linfonodos mediastínicos aumentados de tamaño. Glándula tiroidea difusamente aumentada tamaño, sin cambios. Marcapaso en región pectoral derecha con extremos distales de los electrodos en la aurícula y VD. Esqueleto torácico sin lesiones de aspecto agresivo.

IMPRESIÓN DIAGNÓSTICA:
Atelectasia - condensación de los segmentos basales posteriores bilaterales y banda posiblemente atelectásica lingular, de aspecto considerado atípico para COVID 19. Aumento del derrame pericárdico, actualmente moderado a severo, con signos de pericarditis. Derrame pleural bilateral moderado, no presente previamente. Signos sugerentes de trombosis crónica de vena yugular derecha. Nódulos pulmonares derechos, sin cambios. Leve enfisema paraseptal derecho, sin cambios. Ateromatosis cálcica aortocoronaria vasos supraaórticos.